INFORME DE TC DE TÓRAX
HALLAZGOS: Tráquea y bronquios principales permeables. No se identifica focos de condensación en el parénquima pulmonar. En el lóbulo inferior izquierdo se identifica múltiples nódulos centrolobulillares de mayor representación hacia los segmentos posterior y anteromedial, asociados a algunas bronquiolectasias, también visibles a nivel de base pulmonar derecha. Pequeña opacidad en vidrio esmerilado en el segmento ápico-posterior del lóbulo superior izquierdo, inespecífica. Pequeños nódulos menores a 3 mm de diámetro en segmento posterior del lóbulo superior derecho y segmento superior del lóbulo inferior derecho. No se identifica derrame pleural. Aorta y sus ramas principales de calibre conservado. No se identifica linfonodos mediastínicos mayores de 10 mm de diámetro. Corazón de tamaño conservado. No se identifica derrame pericárdico.
IMPRESIÓN: Los hallazgos descritos en relación al lóbulo inferior izquierdo impresionan en el contexto de bronquiolitis, probablemente infecciosa. Pequeños nódulos pulmonares derechos, inespecíficos.